Tomografía computada de tórax

Hallazgos:
Examen técnicamente adecuado, con buena opacificación de la arteria pulmonar y sus ramas. No se observan defectos de llene en el árbol arterial pulmonar que sugieran tromboembolismo. Tronco de la arteria pulmonar de 29 mm de diámetro. Corazón aumentado de tamaño. Calcificaciones coronarias. Vasos supraaórticos marcadamente elongados, con algunas placas ateromatosas calcificadas. Aorta torácica de calibre conservado, con placas calcificadas en el arco y porción descendente. No se observan linfonodos mediastínicos aumentados de tamaño. Cambios postquirúrgicos de toracotomía izquierda y revascularización miocárdica. Cicatrices parenquimatosas en segmento anterior del lóbulo superior izquierdo y material de sutura en la periferia del pulmón. Clips quirúrgicos en mediastino. Árbol traqueo-bronquial principal permeable. Tubo endotraqueal a 36 mm de la carina. Focos de atenuación en vidrio esmerilado parcheados de predominio peribroncovascular y algunos periféricos en ambos lóbulos superiores. Focos de condensación atelectasica en el lóbulo medio y ambos lóbulos inferiores. Leve enfisema centroacinar no confluente, bilateral. Moderado derrame pleural bilateral, mayor a derecha. No se observa linfonodos mediastínicos mayores de 10 mm. Secuelas de fracturas de arcos costales posteriores izquierdos.

Impresión diagnóstica:
Examen sin evidencias de tromboembolismo pulmonar. Derrame pleural bilateral mayor a derecha. Focos de atenuación en vidrio esmerilado, que pueden reflejar compromiso inflamatorio-infeccioso versus edema. Condensaciones atelectasicas bibasales.